Hallazgos:
Árbol traqueo-bronquial principal permeable. Atelectasia subsegmentaria lingular inferior. No se observa focos de condensación. Pequeño nódulo pulmonar de 3 mm en el segmento apicoposterior del lóbulo superior izquierdo (imagen 62) con estabilidad con respecto a su tamaño. Pequeño nódulo pulmonar subpleural de 3 mm en el segmento superior del lóbulo inferior derecho (imagen 173). Superficies pleurales sin alteraciones. No se observa derrame pleural. Pericardio sin alteraciones. Corazón de tamaño normal. Grandes vasos mediastínicos de trayecto y calibre conservado. No se identifican linfonodos mediastínicos aumentados de tamaño. No se observa lesiones óseas traumáticas ni infiltrativas. Engrosamiento parietal del esófago distal conocido.

Impresión:
Pequeño nódulo pulmonar izquierdo estable. Resto del estudio sin cambios significativos.